TC de tórax

Hallazgos:
Vía aérea principal permeable. Atelectasia completa del lóbulo inferior izquierdo y atelectasia del segmento basal posterior del lóbulo inferior derecho. Derrame pleural izquierdo moderado, no loculado y derrame pleural leve a derecha. No se observa focos de condensación. Nódulo pulmonar sólido de 6 mm en el segmento anterior del lóbulo superior derecho (103). Grandes vasos mediastínicos permeables y de calibre normal. Corazón de tamaño normal. No se observa derrame pericárdico. No se observaron adenopatías. Alteración difusa de la densidad ósea, con esclerosis especialmente de cuerpos vertebrales cervicales inferiores, inespecífica.

Impresión:
Nódulo pulmonar del lóbulo superior derecho, de naturaleza indeterminada. Derrame pleural bilateral mayor a izquierda. Atelectasia lobar inferior izquierda.